TC de tórax
Hallazgos: Aorta torácica de calibre normal, mide 34 mm en segmento ascendente y 26 mm segmento descendente, no presentando evidencias de disección, hematoma mural ni úlcera penetrante. La secuencia de emergencia de los troncos supraaórticos es convencional, origen independiente para la arteria vertebral izquierda desde el arco. Troncos supraaórticos proximales permeables de pared fina. Las arterias coronarias presentan origen habitual desde los senos correspondientes, evidenciándose múltiples dilataciones aneurismáticas: en la arteria coronaria derecha proximal de 6 mm con oclusión del vaso a distal, arteria descendente anterior proximal (anerurisma sacular de 10 mm) y circunfleja también en su tercio proximal, con un aneurisma fusiforme que alcanza 10 mm. Corazón aumentado de tamaño con cicatriz adelgazada de pared inferior en el tercio basal y area hipodensa en pared ántero-lateral del ventrículo izquierdo. Arteria pulmonar de calibre normal, permeable sin evidencias de tromboembolismo. Tráquea y bronquios principales permeables, pulmones poco insuflados con bandas atelectásicas bibasales. Tiroides difusamente aumentada de tamaño.
Impresión diagnóstica: Aneurismas coronarios proximales de los tres vasos, los principales diagnósticos diferenciales corresponden a enfermedad de Kawasaki y arteritis de Takayasu. Cicatriz de infarto no reciente de pared inferior en tercio basal del ventrículo izquierdo, area hipoperfundida de pared lateral alta posiblemente isquemica. Examen negativo para síndrome aórtico agudo y tromboembolismo pulmonar. Bocio.